Informe de TC de tórax
Hallazgos: Árbol traqueo-bronquial principal permeable. Han aumentado las opacidades en vidrio esmerilado asociada a áreas de engrosamiento intersticial con patrón reticular de mayor cuantia respecto a estudio previo, el que presenta predominio de lóbulos superiores y LM, de distribución peribroncovascular y periférica, con bronquiolectasias y bronquiectasias por tracción. Existe algunas áreas de escasa panalización periférica, especialmente a nivel del segmento superior del LID que no estaban presentes previamente. Enfisema centrolobulillar de predominio de lóbulos superiores. Nódulo pulmonar de discreto mayor tamaño respecto a estudio previo, ubicado en el segmento ápico-posterior del LSI (Img. 52). Nódulos calcificados en ambos lóbulos superiores sin cambios. Superficies pleurales y pericardio sin alteraciones. Corazón aumentado de tamaño con válvula de reemplazo aórtico. Calcificaciones gruesas en el VI. Grandes vasos mediastínicos de trayecto y grosor conservados. Placas parietales calcificadas en aorta y troncos supraórticos. No se observan linfonodos mediastínicos aumentados de tamaño. Pequeñas hernias diafragmáticas de contenido adiposo a nivel del pilar izquierdo. Esqueleto torácico sin lesiones de aspecto agresivo. Cambios degenerativos en cuerpos vertebrales y fracturas costales antiguas derechas. Clips quirúrgicos en LID.
Impresión: Enfermedad pulmonar difusa con patrón inconsistente con UIP, y de mayor progresión de su componente fibroso. Enfisema pulmonar. Opacidad nodular izquierda de leve mayor tamaño que en estudio previo. Ateromatosis aórtica y de troncos supraórticos. Cambios post-quirúrgicos de recambio valvular protésico.